INFORME DE TC DE TÓRAX

HALLAZGOS:
Árbol traqueo-bronquial principal permeable. Pulmones adecuadamente insuflados, sin imágenes de condensación. Pequeños nódulos calcificados de hasta 4 mm en el segmento basal posterior del lóbulo inferior derecho (imágenes 235-239), de aspecto benigno. Tenue opacidad nodular de 5 mm en el segmento superior del lóbulo inferior izquierdo (imagen 184). Leve enfisema de predominio paraseptal apical derecho. No se observa derrame pleural Dilatación ventricular izquierda. Placas ateromatosas calcificadas proyectadas en la arteria coronaria DA. Pericardio sin alteraciones Grandes vasos mediastínicos de trayecto y calibre normales. Placas ateromatosas calcificadas en aorta y vasos supraaórticos. No se observan linfonodos mediastínicos aumentados de tamaño. Esqueleto torácico sin evidencia de lesiones traumáticas ni destructivas. Cambios degenerativos multisegmentarios.

IMPRESIÓN:
Leve enfisema pulmonar de predominio paraseptal. Nódulos calcificados basales derechos, benignos. Dilatación ventricular izquierda. Ateromatosis aortocoronaria.